Hallazgos: Árbol tráqueo-bronquial principal permeable. Ascenso de hemidiafragma izquierdo, sin imágenes de condensación. 3 nódulos pulmonares pequeños, menores de 3 mm. uno en segmento superior de LID, uno en segmento superior de LII y uno en segmento basal lateral de LII. No se observa derrame pleural. Grandes vasos mediastínicos de trayecto y calibre normal. Tronco de arteria pulmonar mide 24 mm. Ateromatosis cálcica de la aorta. Corazón de tamaño normal. No se observa linfonodos mediastínicos aumentados de tamaño.
Impresión: Pequeños nódulos pulmonares de naturaleza indeterminada.